Tomografía computada de tórax
Descripción de hallazgos: Moderado derrame pleural bilateral mayor a derecha, de mayor cuantía que en último control, asociado a atelectasias bibasales sin cambios. Pulmones levemente hipoinsuflados, predominantemente a derecha donde se observa un ascenso del hemidiafragma derecho. Persisten opacidades en vidrio esmerilado en el segmento língular sin cambios, haciéndose evidentes en el presente estudio focos de similares características hacia el lóbulo superior izquierdo. Traquea y bronquios principales permeables. No se observa linfonodos mediastínicos mayores de 10 mm. Corazón de tamaño en límite superior, sin signos de derrame pericárdico. Grandes vasos mediastínicos de calibre normal. Calcificaciones parietales aórticas. Sonda enteral.
Impresión: Moderado derrame pleural bilateral, mayor a derecha, de mayor cuantía que en ultimo control. Opacidades en vidrio esmerilado en la língula y lóbulo superior izquierdo de aspecto inespecífico.